Tomografía computada de tórax

Hallazgos:
Árbol traqueo-bronquial principal permeable. Nódulo de la región subglótica de 16 x 14 mm. adherida a la pared posterior. Pulmones adecuadamente insuflados, sin imágenes de condensación ni nódulos mayores de 4 mm. Superficies pleurales y pericardio sin alteraciones. Corazón de tamaño normal. Grandes vasos mediastínicos de trayecto y calibre normales. No se observan linfonodos mediastínicos aumentados de tamaño. Esqueleto torácico sin lesiones traumáticas ni infiltrativas evidentes. Implantes mamarios bilaterales. Cambios postquirúrgicos gástricos.

Impresión:
Nódulo de la región subglótica. Examen sin signos de diseminación intratorácica.